Tomografía computada de tórax

Descripción de hallazgos:
Árbol traqueo bronquial principal permeable. Engrosamiento de las paredes bronquiales, con impactación mucosa de algunos bronquios subsegmentarios basales izquierdos. Pulmones sin imágenes de condensación. Opacidades centrolobulillares, algunas con morfología de “árbol en brote” en lóbulo superior derecho y língula y en menor medida, en segmento superior del LII y lóbulo medio. Bandas atelectásicas bibasales. Persisten los nódulos pulmonares bilaterales sin variaciones significativas, el de mayor tamaño ubicado en el segmento posterior del LSD mide 17 mm (imagen 137). No se observa derrame pleural ni pericárdico. Corazón de tamaño normal. Grandes vasos mediastínicos de trayecto y calibre normal. No se observa linfonodos mediastínicos aumentados de tamaño. Ha aparecido una adenopatía cervical inferior izquierda de 13 mm. Leve mayor tamaño de la lesión expansiva del arco anterior de la 2° costilla izquierda con componente de partes blandas que se extiende al mediastino e invade pleura, pericardio y grasa del mediastino, mide actualmente 77 x 56 mm. Persisten los numerosos osteocondromas en escápula derecha y costales. Se mantienen sin variaciones significativas las lesiones focales de predominio esclerótico en cuerpos vertebrales dorsales y esternón. Reservorio de quimioterapia región pectoral derecha con catéter con extremo distal en aurícula derecha.

Impresión diagnóstica:
Aumento de tamaño de la masa de la segunda costilla izquierda. Adenopatías cervicales inferiores izquierdas. Resto del estudio sin variaciones significativas.